TOMOGRAFÍA COMPUTADA DE TÓRAX

HALLAZGOS:
Árbol traqueo-bronquial principal permeable. No se observa imágenes de condensación. Nódulos de 3 mm en el lóbulo medio (imagen 93) y basal posterior del lóbulo inferior derecho (imagen 89), sin mayores cambios. Superficies pleurales y pericardio sin alteraciones. Grandes vasos mediastínicos de calibre y trayecto normales. No se observa linfonodos mediastínicos aumentados de tamaño. Corazón de tamaño normal. Esqueleto torácico sin lesiones traumáticas ni infiltrativas evidentes. Reservorio de quimioterapia en región pectoral izquierda con extremo distal insinuado en vena cava superior.

IMPRESIÓN:
Nódulos pulmonares en lóbulo medio y lóbulo inferior derecho sin mayores cambios respecto a examen previo